Informe de TC de tórax

Hallazgos:
Árbol traqueo bronquial principal permeable. No se observan focos de condensación . Tres nódulos pulmonares no calcificados menores de 3 mm. en LSD. Grandes vasos mediastínicos permeables, de configuración y calibre normal. No se observan adenopatías mediastínicas. Corazón de tamaño normal. Anterior a manubrio esternal en el tejido celular subcutáneo, se observa nódulo bien definido, de 13 mm de diámetro.

Impresión diagnóstica:
Nódulo dermoepidermico pared torácica anterior. Pequeños Nódulos pulmonares, mas probablemente de naturaleza benigna.